Hallazgos:
Árbol tráqueo-bronquial principal permeable. Grandes vasos mediastínicos de trayecto y calibre normal. Pulmones bien insuflados, sin imágenes de condensación. Nódulo de 3 mm en el segmento apical del LSD (imagen 67) No se observa derrame pleural. Se observan linfonodos mediastinicos paratraqueales, prevasculares y aortopulmonares, todos menores de 10 mm en el eje menor. No se observan masas mediastínicas. Corazón de tamaño normal. Nódulo hipodenso tiroideo derecho de 6 mm.

Impresión:
Pequeño nódulo pulmonar derecho de naturaleza indeterminada. Nódulo tiroideo derecho